TC de tórax

Hallazgos:
Árbol traqueo bronquial principal permeable. No observo focos de condensación . Nódulo sólido de 5 mm en el segmento basal lateral del lóbulo inferior izquierdo (imagen 111). Superficies pleurales y pericardio normales. Corazón de tamaño normal. Grandes vasos mediastínicos de trayecto y calibre normales. No se observa linfonodos mediastínicos aumentados de tamaño. Esqueleto torácico sin lesiones óseas traumáticas ni destructivas.

Impresión:
Nódulo pulmonar izquierdo de naturaleza indeterminada.